Hallazgos:
Tráquea y bronquios principal de calibre normal, permeables. Bronquio traqueal para segmento apical del lóbulo superior derecho. Bronquiectasias aisladas en el segmento superior del lóbulo inferior derecho. No se han agregado lesiones nodulares pulmonares ni áreas de condensación. No se observa derrame pleural Corazón de tamaño normal. Arteria pulmonar de calibre conservado. Aorta de calibre y trayecto normales. Secuelas de trombosis venosa yugular interna derecha. No se han agregado adenopatías en mediastino. Catéter en quimioterapia con extremo distal en vena cava superior. No se han agregado lesiones óseas. Glándula tiroides con pequeños nódulos hipodensos, sin cambios

Impresión:
Examen sin evidencias de diseminación al tórax.